Tomografía computada de tórax
Hallazgos: Estenosis de la tráquea craneal al sitio de traqueostomía, con obliteración prácticamente completa del lumen tanto en inspiración como en espiración. Tubo traqueostomía bien posicionado. Tráquea distal al tubo, permeable y de calibre conservado, con algunas secreciones. Árbol bronquial principal permeable. Parénquima pulmonar sin imágenes de condensación. Tenues y escasas opacidades centrolobulillares en vidrio esmerilado en el segmento posterior del lóbulo superior derecho, língula y lóbulo inferior derecho. Pequeño nódulo sólido de 3 mm en el segmento superior del lóbulo inferior derecho, inespecífico. Opacidades pericisurales bilaterales parcialmente calcificadas, de aspecto residual. Grandes vasos mediastínicos de calibre y trayecto conservado. Superficies pleurales y pericardio sin alteraciones. Corazón de tamaño normal. No se identifican adenopatías mediastínicas. Esqueleto torácico sin lesiones agresivas evidentes.
Impresión diagnóstica: Tenues opacidades centrolobulillares de aspecto inflamatorio infeccioso. Estenosis traqueal craneal al sitio de traqueostomía.